TOMOGRAFÍA COMPUTADA DE TÓRAX

DESCRIPCIÓN DE HALLAZGOS:
Árbol traqueo-bronquial principal permeable. Nódulos calcificados benignos del lóbulo superior izquierdo (imagen 104 y 117). No se identifica nódulos pulmonares sospechosos. Tampoco se observa imágenes de condensación. Superficie pleural y pericardio sin alteraciones. No se identifica linfonodos mediastínicos ni axilares aumentados de tamaño. Esqueleto torácico sin lesiones de aspecto traumático ni destructivos evidentes. Reservorio de quimioterapia subcutáneo pectoral derecho con extremo de catéter en vena cava superior.

IMPRESIÓN DIAGNÓSTICA:
Examen sin evidencias de diseminación al tórax secundario a su enfermedad de base.